TC de tórax
Hallazgos: Aorta torácica de calibre y trayecto conservados en todos sus segmentos. Segmento Medida (mm) Anillo valvular aórtico 22 Porción sinusal 38 Unión sino-tubular 33 Aorta ascendente proximal 39 Aorta ascendente distal 38 Arco aórtico transverso 38 Arco aórtico distal 38 Istmo 39 Aorta descendente 59 Aorta infradiafragmática 34 Aorta a la altura del tronco celíaco 33 Aorta a la altura de la arteria mesentérica superior 32 Aorta a la altura de las arterias renales 32 Aorta infrarrenal 25 Tronco de la arteria pulmonar de 27mm de diámetro. No se observan defectos de llene en el árbol arterial pulmonar compatibles con trombos. Cámaras cardiacas de tamaño conservado, con relación VD/VI < 1. Corazón de tamaño normal. Grandes vasos supraaórticos elongados y sinuosos. Calcificaciones parietales aórticas, en coronarias y en ramas viscerales abdominales. En aorta descendente, 43 mm distal al arco aórtico, se identifica una dilatación fusiforme de 13 cm de longitud, con trombosis parcial del lumen. Con corte de sección transversal el diámetro máximo es de 59 mm. No se observa flap de disección ni úlcera penetrante aórtica. No se observan signos de rotura. Aorta distal a hematoma presenta angulación hacia la derecha de 79.8°. Linfonodos mediastínicos de tamaño normal. Superficies pleurales y pericardio sin alteraciones. Árbol traqueo-bronquial principal permeable. Pulmones adecuadamente insuflados, sin imágenes de condensación ni nódulos. Bandas altectásicas basales izquierdas. Pequeñas áreas de enfisema pulmonar paraseptal. Glándula tiroidea aumentada de volumen en el lóbulo derecho. Esqueleto torácico sin lesiones.
Impresión: Dilatación aneurismática de aorta descendente, sin signos de complicación. Ateromatosis aorto-coronaria y de ramas viscerales. Mínimo enfisema pulmonar.